TC de tórax

Descripción de hallazgos:
Cáncer de colon, quimioterapia, evaluar respuesta a tratamiento. Se cuenta con examen de julio de 2019. Hallazgos. Vía aérea principal permeable. Divertículo traqueal posterolateral derecho. No se observa focos de condensación ni nódulos pulmonares. Leve enfisema pulmonar paraseptal y trazas de enfisema centrolobulillar. No se observa derrame pleural. Bandas atelectásicas basales izquierdas. Dilatación y defectos de llenado centrales en la arteria para el lóbulo inferior derecho, con extensión a ramas segmentarias, compatibles con trombos. Otros defectos de llenado similaes en la rama para el segmento anterior del lóbulo superior izquierdo y en ramas subsegmentarias de la língula. El tronco arterial pulmonar de calibre conservado. Corazón de tamaño conservado. No se observa derrame pericárdico. Aorta torácica permeable de calibre normal, con calcificaciones parietales. Linfonodos paracardíacos derechos de hasta 5 mm. Hernia diafragmática posterior derecha con contenido adiposo. Reservorio de quimioterapia subcutáneo pectoral derecho con extremo de catéter en aurícula derecha. Sin lesiones óseas de carácter agresivo.

Impresión:
Sin evidencia de diseminación torácica. Tromboembolismo pulmonar lobar y segmentario derecho y subsegmentario izquierdo de aspecto agudo, sin signos de sobrecarga ventricular derecha. Enfisema pulmonar.